Hallazgos:
Árbol traqueo-bronquial principal permeable. Engrosamiento bronquial difuso y secreciones traqueales. Algunas bronquiectasias cilíndricas en ambos lóbulos inferiores. No se identifican imágenes de condensación. Patrón de atenuación en mosaico bilateral, con opacidades en vidrio esmerilado predominante en lóbulos inferiores, retículo de distribución subpleural en ambos campos pulmonares y escasas opacidades nodulares centrolobulillares mal definidas. Leve enfisema centrolobulillar y paraseptal de predominio lóbulos superiores. Imágenes quísticas, posiblemente enfisematosas, de hasta 8 mm en el segmento lateral de lóbulo medio y segmento basal posterior de lóbulo inferior derecho. Nódulos sólidos de 5 mm en el segmento lateral del lóbulo medio (imagen 162, serie 1) y de 4 mm en el segmento basal lateral del lóbulo inferior derecho (imagen 180, serie 1). Opacidades atelectásicas bibasales. Pericardio sin alteraciones. No se observa derrame pleural ni neumotórax. Corazón de tamaño normal. Calcificaciones en vasos coronarios. Tronco de la arteria pulmonar de 31 mm. Restantes grandes vasos mediastínicos de calibre y trayecto normales. Extensas placas ateromatosas hipodensas parcialmente calcificadas en aorta, con mayor compromiso del segmento descendente y en vasos supraaórticos. Adenopatías mediastínicas subaórtica, subcarinales y paratraqueales inferiores derechas de hasta 11 mm. Adenopatías hiliares derechas de hasta 15 mm. Esqueleto torácico sin lesiones traumáticas ni infiltrativas evidentes.

Impresión diagnóstica:
Los hallazgos descritos pueden estar en contexto de enfermedad intersticial pulmonar relacionada al tabaco. Nódulos sólidos pulmonares derechos, de naturaleza indeterminada. Enfisema pulmonar leve. Dilatación del tronco de la arteria pulmonar. Adenopatías mediastínicas e hiliares derechas, inespecíficas. Ateromatosis aortocoronaria y de vasos supraaórticos.